Tomografía computada de tórax

Hallazgos:
Tubo traqueal con extremo distal a 28 mm de la carina. Se ha instalado una sonda enteral, con extremo distal en cámara gástrica. Vía venosa izquierda, con extremo insinuadose a vena cava superior. Examen técnicamente adecuado, con buena opacificación de la arteria pulmonar y sus ramas. No se observan defectos de llene en el árbol arterial pulmonar compatibles con trombos. Tronco de la arteria pulmonar de 34 mm de diámetro, sin cambios. Cámaras cardiacas de tamaño conservado, con relación VD/VI < 1. Grandes vasos mediastínicos sin alteraciones. Persisten las múltiples áreas de atenuación en vidrio esmerilado, de distribución periférica y peribroncovascular, bilaterales, difusas. Aparición de focos de condensación de los segmentos anteriores de ambos lóbulos superiores y del lóbulo medio. Resto del estudio sin variaciones.

Impresión:
Examen sin evidencias de tromboembolismo pulmonar. Focos de condensación en ambos lóbulos superiores y lóbulo medio, de aspecto infeccioso. Focos de vidrio esmerilado bilaterales, sin cambios. Resto sin modificaciones significativas.